TC de tórax
Hallazgos: Ocupación del lumen del bronquio para los segmentos basales del lóbulo inferior izquierdo. Tráquea y restantes bronquios principales permeables. Tubo traqueal con extremo distal a 42 mm de la carina. Pulmones disminuidos de volumen, mayor a izquierda. Condensación atelectásica de gran parte del lóbulo inferior izquierdo, atelectasias de los segmentos basales medial y posterior del lóbulo inferior derecho, y atelectasias subsegmentarias del lóbulo superior izquierdo. Nódulos pulmonares en ambos lóbulos superiores de hasta 6 mm a derecha, algunos de ellos calcificados. Discreto enfisema centrolobulillar y paraseptal. No se aprecia derrame pleural ni pericárdico. Corazón de tamaño normal. Grandes vasos mediastínicos de calibre y tamaño normales, con ateromatosis aórtica, coronarias y de rama supra aórticas. No se observa linfonodos mediastínicos aumentado de tamaño. No se identifican lesiones óseas destructivas en el esqueleto torácico. Ausencia de tejido mamario y pezón izquierdos. Nódulos suprarrenales bilaterales de hasta 18 mm a izquierda, con densidad menor a 10 UH, compatibles con adenomas. Quiste renal derecho de 30 mm. Vesícula sobredistendida, sin cambios inflamatorios circundantes.
Impresión: Condensación atelectásica de gran parte del lóbulo inferior izquierdo, con ocupación del lumen del bronquio para los segmentos basales. Atelectasias de menor extensión inferior derecho y lóbulo superior izquierdo. Nódulos pulmonares bilaterales de naturaleza indeterminada. Leve enfisema centrolobulillar y paraseptal. Tenue ateromatosis aortocoronaria y rama supra aórtica. Adenomas suprarrenales bilaterales. Quiste renal derecho. Sobredistensión vesicular.